Tomografía computada de tórax
Hallazgos: Árbol traqueobronquial principal permeable, con algunas calcificaciones parietales bronquiales bilaterales, sin cambios. No se observan imágenes de condensación ni nódulos sospechosos. Algunos nódulos bilaterales con un patrón de calcificación benigna de hasta 5 mm. Bandas atelectasias subsegmentarias bibasales y en lóbulo medio y un quiste aéreo de 11 mm en segmento basal del lóbulo inferior derecho, sin cambios. Superficies pleurales sin alteraciones. No se observa derrame pleural. Corazón de tamaño normal. Pericardio fino, sin derrame. Calcificaciones de vasos coronarios y de los planos valvulares aórtico y mitral. Grandes vasos mediastínicos de calibre y trayecto normales. Calcificaciones parietales aórticas y en arteria subclavia derecha. Signos de trombosis crónica de la vena yugular interna derecha, sin cambios. No se observan linfonodos mediastínicos mayores de 10 mm. Linfonodos epipericárdico derecho de 9mm y otros paraesofágico izquierdo y paraaórtico derecho de 7 mm, sin cambios. Reservorio de quimioterapia en región pectoral derecha con extremo distal del catéter en vena cava superior. Esqueleto torácico sin lesiones de aspecto agresivo.
Impresión: Examen sin evidencia de diseminación torácica de primario conocido. Ateromatosis aortocoronaria y de vasos supraaórticos. Signos de trombosis crónica de la vena yugular interna derecha. Calcificaciones de planos valvulares aórtico y mitral.